TC de tórax

Hallazgos:
Árbol traqueo bronquial principal permeable. No se observan imágenes de condensación. Escasas opacidades reticulares intralobulillares y algunas pequeñas bronquiolo ectasias por tracción adyacentes a osteofitos dorsal bajo en el segmento basal posterior del lóbulo inferior derecho, sin mayor significancia patológica. Persiste nódulo adosado a la pleura de 4 mm en el segmento lateral del lóbulo medio (imagen 86) y nódulo sólido subpleural de 3 mm en el segmento posterior del lóbulo superior derecho (imagen 58). Ha aparecido un pequeño nódulo de 2 mm de aspecto sólido en el segmento apico posterior del lóbulo superior izquierdo (imagen 35). Superficies pleurales y pericardio sin alteraciones. Grandes vasos mediastínicos de trayecto y calibre normal. Placas ateromatosas calcificadas aórticas y arterias coronarias, sin cambios. No se observan linfonodos mediastínicos aumentados de tamaño. Corazón de tamaño normal. Reservorio quimioterapia subcutáneo sin cambios de posición. Signos de trombosis venosa crónica. Cambios degenerativos de columna dorsal. No se observan lesiones óseas de aspecto agresivo.

Impresión:
Nódulos pulmonares descritos previamente estables. Pequeño nódulo pulmonar del lóbulo superior derecho, no evidente en estudio previo.